TC de tórax
Descripción de hallazgos: Tráquea y bronquios principales permeables, de paredes engrosadas. Extensas bronquiectasias quísticas que comprometen el lóbulo superior derecho y gran parte del pulmón izquierdo, éste último muy disminuido de volumen. Focos de vidrio esmerilado peribroncovasculares en el lóbulo inferior derecho. Condensación - atelectasia del segmento basal anteromedial del lóbulo inferior izquierdo. Leve derrame pleural bilateral, a pleura basal izquierda impresiona engrosada en este estudio no contrastado. Dilatación de la arteria pulmonar, el tronco mide 40 mm. También está levemente dilatada la raíz aórtica hasta 41 mm en la región sinusal. Calcificaciones parietales aórticas y en troncos supraaórticos. Corazón de tamaño conservado. Leve derrame pericárdico. Calcificaciones en arterias coronarias. Tiroides con nódulos hipodensos. Adenopatías prevasculares izquierdas de hasta 15 mm en el eje menor. Esclerosis y acuñamiento de cuerpo vertebral T11. Fracturas del cuarto y séptimo arco costales anteriores derechos, sin desplazamiento significativo de los segmentos óseos. Contenido denso en el lumen vesicular, puede corresponder a barro biliar.
Impresión diagnóstica: Extensas bronquiectasias quísticas bilaterales y atelectasia secuelar del lóbulo superior derecho y de gran parte del pulmón izquierdo, posiblemente secundario a TBC. Focos de vidrio esmerilado del lóbulo inferior derecho de aspecto inflamatorio. Foco de condensación - atelectasia del lóbulo inferior izquierdo. Leve derrame pleural bilateral. Signos de hipertensión pulmonar. Ateromatosis aortocoronaria. Leve dilatación de raíz aórtica. Leve derrame pericárdico. Adenopatías mediastínicas. Nódulos tiroideos. Fracturas costales derechas y vertebral dorsal inferior.